INFORME DE TC DE TÓRAX
ANTECEDENTES: Disnea en estudio. Dolor torácico izquierdo, neumonía antigua noviembre de 2019.
HALLAZGOS: Adecuada opacificación de la arteria pulmonar y sus ramas principales, no identificando defectos de llene en el árbol arterial pulmonar sugerentes de tromboembolismo pulmonar. Corazón de tamaño normal, con relación VD / VI menor de 1. Tronco de la arteria pulmonar de calibre conservado, mide 25 mm. Aorta torácica de calibre normal en todos sus segmentos, sin imágenes sugerentes de disección. Presenta leve ateromatosis hipodensa en el segmento descendente. Superficies pleurales y pericardio sin alteraciones. Vía aérea central principal permeable. No se identifican focos de condensación ni nódulos pulmonares sospechosos. Linfonodos mediastínicos menores de 10 mm. Esqueleto torácico sin lesiones agresivas evidentes. Glándula tiroides de aspecto heterogénea y aumentada de tamaño, con nódulos hipodensos y algunas calcificaciones. En particular el lóbulo tiroideo izquierdo presenta extensión intratorácica y un gran nódulo que mide 24 mm.
IMPRESIÓN: Estudio sin hallazgos de tromboembolismo pulmonar. Leve ateromatosis aórtica. Bocio multinodular, con extensión intratorácica. Considerar evaluar dirigidamente con ecografía.